Informe de TC de tórax

Hallazgos:
Árbol traqueobronquial principal permeable. Pulmones sin imágenes de condensación. Nódulos pulmonares centrolobulillares menores de 3 mm, sólidos y subsólidos, de distribución periférica, bilaterales, de predominio en las regiones medias y superiores, se asocian a pequeños quistes aéreos de pared fina de hasta 6 mm en el lóbulo superior izquierdo. Superficies pleurales y pericardio sin alteraciones. Corazón de tamaño normal. Grandes vasos mediastínicos de calibre normal. Ateromatosis aórtica, de arterias coronarias y troncos arteriales supraórticos. No se observan linfonodos mediastínicos aumentados de tamaño. Esqueleto torácico sin lesiones de aspecto agresivo. Pequeña hernia hiatal por deslizamiento.

Impresión:
Nodulillos pulmonares bilaterales que, por sus características, impresionan en contexto de bronquiolitis respiratoria relacionada con hábito tabáquico. Ateromatosis aortocoronaria y supraórtica. Pequeña hernia hiatal.